Informe de TC de tórax
Descripción de hallazgos: Tráquea y bronquios principales permeables, de calibre normal. Focos de condensación redondeados en vidrio esmerilado, algunos de ellos con patrón de "crazy paving" ubicados en todos lóbulos, de predominio en lóbulos inferiores. Engrosamiento septal liso de predominio en lóbulos superiores. Enfisema pulmonar paraseptal y centrolobulillar moderado. Derrame pleural bilateral leve, mayor a derecha No se observa linfonodos mediastínicos mayores de 10 mm. Corazón de tamaño normal. Sin derrame pericárdico. Grandes vasos mediastínicos de trayecto y calibre normal. Ateromatosis aórtica. Cambios degenerativos de columna dorsal. Fractura por aplastamiento de cuerpos vertebrales T3 y T9. Secuela de fractura de la clavícula izquierda con alambres continuos. Incidentalmente se identifican cálculos en vesícula biliar.
Impresión: Hallazgos descritos son altamente sugerente de neumonía por covid-19. Signos de edema pulmonar. Leve derrame pleural bilateral, mayor a derecha. Enfisema pulmonar. Ateromatosis aórtica. Colelitiasis Fractura por aplastamiento de cuerpos vertebrales T3 y T9.